INFORME DE TC DE TÓRAX

HALLAZGOS:
En el territorio vascular pulmonar no se observa defectos de llene que sugieran tromboembolismo. El tronco de la arteria pulmonar es de calibre normal. Corazón de tamaño normal. La relación ventrículo derecho - ventrículo izquierdo es menor de 1. Aorta torácica de trayecto y calibre conservado. Traquea y bronquios permeables. Atelectasias bibasales posteriores Leve derrame pleural izquierdo. Enfisema en las partes blandas de la pared torácica y neumomediastino. Leve neumotórax bilateral. Cambios quirúrgicos de la región distal del esófago.

IMPRESIÓN:
Examen sin hallazgos sugerentes de tromboembolismo pulmonar o sobrecarga ventricular derecha. Atelectasias basales bilaterales. Leve derrame pleural izquierdo. Leve neumotórax bilateral. Enfisema de las partes blandas de la pared torácica y neumomediastino.